Informe de TC de tórax

Hallazgos:
Árbol traqueo-bronquial principal permeable. Pulmones sin imágenes de condensación. Nódulo sólido de 4 mm en el segmento superior del LID (imagen 179), sin cambios de tamaño. Nódulo cisural derecho de 2mm (imagen 178), poco comparable entre exámenes por artefacto de volumen parcial, impresiona de similar tamaño. No han aparecido otros nódulos. Quiste pulmonar del lóbulo superior derecho, no presenta variaciones. Superficies pleurales y pericardio sin alteraciones. Corazón de tamaño normal. Grandes vasos mediastínicos de trayecto y calibre normales. No se observa linfonodos mediastínicos ni hiliares aumentados de tamaño. Esqueleto torácico sin lesiones infiltrativas evidentes. Reservorio de quimioterapia en hemitórax derecho con extremo distal de catéter en vena cava superior.

Impresión:
Pequeña nódulos pulmonares derechos, estables respecto a estudio previo. Resto del examen sin variaciones.